Tomografía computada de tórax

Hallazgos:
Árbol traqueo-bronquial principal permeable. Ascenso del hemidiafragma izquierdo. No se observa imágenes de condensación. Opacidad pleuro pulmonar en segmento basal anterior del lóbulo inferior izquierdo, de aspecto residual. Nódulo en el lóbulo medio de 4 mm (imagen 148), sin cambios respecto a estudio previo. Nódulo paracisural derecho de 4 mm con aspecto de linfonodo. Clips quirúrgicos y elementos de sutura a nivel hiliar izquierdo. No se observa linfonodos mediastínicos aumentado de tamaño. Esqueleto torácico sin lesiones traumáticas ni destructivas. Catéter de quimioterapia con extremo distal en vena cava superior.

Impresión:
Lobectomía superior izquierda. Nódulo pulmonar derecho sin cambios respecto estudio previo.